Informe de TC de tórax

Hallazgos:
Árbol tráqueo-bronquial principal permeable, con irregularidad de sus paredes y engrosamiento difuso de aspecto inflamatorio. Se observan bronquiectasias a nivel de segmentos basal posterior y lateral del lóbulo inferior derecho y en menor magnitud en el lóbulo inferior izquierdo. En el lado derecho se asocian a impactación mucosa de la vía aérea y perfusión en mosaico compatible con obstrucción de la vía aérea distal. Escasas bronquiectasias en el segmento posterior del lóbulo superior derecho. Se observa atelectasia del segmento língular inferior asociado a bronquiectasias. Pequeños nódulos menores de 3 mm en el lóbulo superior izquierdo y nódulo de 4 mm en el segmento superior del lóbulo inferior derecho. Grandes vasos mediastínicos de trayecto y calibre normal. Ateromatosis aórtica y de arterias coronarias No se observa derrame pleural. Corazón de tamaño normal. No se observa linfonodos mediastínicos aumentados de tamaño.

Impresión:
Bronquiectasias en los segmentos descritos. Atelectasia cicatricial del segmento lingular inferior asociado también a bronquiectasias. Nódulos pulmonares de aspecto tomográfico indeterminado.